Descripción de hallazgos: Vía aérea central permeable. Persiste sin cambios nódulo de 2 mm en la pared posterior de la tráquea. Bronquiectasias varicosas y quísticas en segmento posterior del LSD, basal medial del LID y del segmento superior del LII sin cambios. Persiste tenue patrón de atenuación en mosaico No se observan imágenes de condensación. Pequeño nódulo de 2 mm en el segmento posterior del lóbulo superior derecho. Nódulo de 4 mm en el lóbulo inferior izquierdo periférico. No se observa derrame pleural ni neumotórax. Grandes vasos mediastínicos de trayecto y calibre normales. Corazón de tamaño normal. No se observa derrame pericárdico. No se observan linfonodos mediastínicos aumentados de tamaño. Puente óseo que une el octavo y noveno arcos costales derechos. Reservorio de quimioterapia en el lado derecho de la pared torácica, con catéter que llega hasta la vena cava superior.
Impresión diagnóstica: Nódulo pulmonar del lóbulo superior derecho e inferior izquierdo de naturaleza indeterminada. Signos de enfermedad de vía aérea sin cambios. Pequeño nódulo de la pared membranosa de la tráquea proximal sin cambios.